Tomografía computada de tórax
Descripción de hallazgos: Árbol traqueo-bronquial principal permeable. Pulmones adecuadamente insuflados, sin imágenes de condensación ni nódulos. Pequeño granuloma calcificado derecho. Superficies pleurales y pericardio sin alteraciones. Grandes vasos mediastínicos de trayecto y calibre normales. Corazón de tamaño normal. No se observan linfonodos mediastínicos aumentados de tamaño. Esqueleto torácico sin lesiones.
Impresión diagnóstica: Examen sin hallazgos sugerentes de diseminación secundaria en el tórax.